Hallazgos: Vía aérea principal permeable. Engrosamiento bronquial difuso, con algunas calcificaciones parietales. No se observan imágenes de condensación. Tenues opacidades en vidrio esmerilado y algunas nodulares centrolobulillares en el lóbulo superior derecho. Pequeño nódulo pulmonar en el lóbulo superior izquierdo de 2 mm (imagen 59), inespecífico. Nódulo pulmonar en lóbulo inferior izquierdo calcificado, de 3 mm, benigno. En el segmento anterior del lóbulo superior derecho se identifica una gran lesión quística de paredes finas, con presencia de nivel hidroaéreo y que presenta un amplio contacto con la superficie pleural. Esta lesión actualmente mide 77 x 70 x 66 mm en sus diámetros transverso, anteroposterior y cefalocaudal respectivamente, y es de leve mayor tamaño con respecto a estudio del 2011 (antes descrita de 73 x 55mm en sus diámetros máximos). En el aspecto posterior y superior de la lesión se identifica una estructura tubular que impresiona corresponder a un bronquio en su interior. Corazón aumentado tamaño. Calcificaciones en arterias coronarias, en válvula aórtica y mitral. Pericardio sin alteraciones. No se observa derrame pleural. Grandes vasos mediastínicos de calibre y trayecto normales. Placas ateromatosas calcificadas en aorta y vasos supraaórticos. No se observan linfondos mayores de 10 mm en mediastino. Calcificación en pared torácica superior izquierda, en relación al plano del tejido celular subcutáneo, sin cambios con respecto a estudio previo, de aspecto cicatricial. Esqueleto torácico sin lesiones de aspecto agresivo. Cambios degenerativos en columna dorsal.
Impresión: Lesión quística de pared fina con contenido aéreo en el lóbulo superior derecho, compatible con bula con signos de sobreinfección. Imagen tubular en relación su aspecto supero posterior, que puede corresponder a comunicación bronquial. Opacidades en vidrio esmerilado y centrolobulillares en lóbulo superior derecho, de aspecto infeccioso-inflamatorio. Ateromatosis aorto-coronaria y de vasos supraaórticos. Calcificaciones en válvula aórtica y mitral. Cardiomegalia.